Tomografía computada de tórax

Hallazgos:
Vía aérea principal permeable. No se observan imágenes de condensación ni nódulos sospechosos. Opacidades atelectásicas bibasales. Pericardio sin alteraciones. No se observa derrame pleural. Corazón de tamaño normal. Grandes vasos mediastínicos de trayecto y calibre normales. No se observan linfonodos mediastínicos aumentados de tamaño. Esqueleto torácico sin lesiones traumáticas ni infiltrativas evidentes. Cambios degenerativos en columna dorsal. Marcapaso en región pectoral izquierda, con cables continuos y sus extremos distales en aurícula y ventrículo derechos. Calcificaciones en región mamaria derecha.

Impresión:
Examen sin hallazgos patológicos significativos.